TC de tórax
Antecedentes clínicos: Tumor neuroendocrino. Se compara con tomografía de abril del 2017
Descripción de hallazgos: Tráquea y bronquios permeables. No se observan focos de condensación o nódulos en este control. Ascenso del hemidiafragma derecho y bandas atelectásicas adyacentes. No se observa derrame pleural. Aorta torácica y arteria pulmonar de calibre conservado. Corazón de tamaño normal. Linfonodo paraaórtico izquierdo aumentado de tamaño, mide 10 mm, sin variaciones. Linfonodos cervicales inferiores y axilares normales. Estructura ósea sin lesiones destructivas o infiltrativas.
Impresión: Adenopatía paraaórtica sin cambios